Hallazgos:
Árbol tráqueo-bronquial principal permeable. Foco de relleno alveolar y área en vidrio esmerilado en el segmento posterior y apical del LSD. Nódulo en vidrio esmerilado de 9 mm en el segmento posterior del LSD (imagen 59). Opacidad focal parcialmente calcificada en el segmento posterior del LSD. Nódulo pulmonar sólido en el segmento basal posterior del LII, que mide 5 mm. Escaso enfisema centrolobulillar y paraseptal. Opacidades en banda de aspecto atelectásico en ambas bases pulmonares. Superficies pleural y pericárdica sin alteraciones. Nódulo sólido de 28 x 15 mm en el mediastino anterior en situación prevascular, contactando la aorta ascendente.. Linfonodos mediastínico e hiliares calcificados. Grandes vasos mediastínicos de calibre normal. Aorta elongada. Corazón de tamaño normal. Esqueleto óseo sin lesiones destructivas. Cambios degenerativos de la columna dorsal con bloques vertebrales dorsales. Escoliosis dorsal.

Impresión diagnóstica:
Focos de relleno alveolar y en vidrio esmerilado en el LSD, posiblemente de origen infeccioso inflamatorio. Nódulo en vidrio esmerilado en el LSD, se sugiere controlar en 3 meses. Nódulo sólido en el LII, de aspecto indeterminado. Nódulo mediastínico, en el contexto es sugerente de localización secundaria.